DESCRIPCIÓN DE HALLAZGOS:
Árbol tráqueo-bronquial principal permeable. No se observa foco de condensación ni nódulos pulmonares sólidos, mayores de 4 mm. Bases pleurales y pericárdicas sin alteraciones. No se observa derrame pleural. Corazón de tamaño normal. Grandes vasos mediastínicos de calibre y trayecto conservado. Arteria aorta ascendente 34 mm. Arteria aorta descendente 24 y tronco vertebral pulmonar levemente dilatado mide 32 mm. Calcificaciones de la aorta . Calcificaciones de la válvula aórtica. Linfonodos mediastínicos mayores de 10 mm. Reservorio de quimioterapia en pared torácica superior derecha, con catéter en vena cava superior. Esqueleto óseo sin lesiones destructivas. Nódulos en mama izquierda de 10 mm, sin cambios. Imagen hipodensa bien delimitada, de 46 mm de diámetro mayor, ubicado en región subescapular, compatible con lipoma, sin cambios con respecto a examen previo.

IMPRESIÓN DIAGNÓSTICA:
Sin evidencias de diseminación torácica. Signos de valvulopatía aórtica. Ateromatosis aórtica.